Hallazgos:
Árbol traqueo-bronquial principal permeable. Pulmones adecuadamente insuflados, sin imágenes de condensación ni nódulos mayores de 4 mm. Superficies pleurales y pericardio sin alteraciones. Persiste defecto de llene que ocupa parcialmente el lumen de la vena yugular interna derecha, sin dilatación del vaso, asociado a discreto aumento de densidad del tejido adiposo circundante. La vena cava superior se encuentra permeable. Hay disminución de calibre de la vena innominada y desarrollo de circulación venosa colateral mediastínica, especialmente a izquierda. Restantes vasos mediastínicos sin alteraciones. El tronco de la arteria pulmonar mide 28 mm y la raíz de la aorta mide 32 mm. Cámaras cardiacas de tamaño conservado, con relación VD/VI < 1. No se observa linfonodos mediastínicos aumentados de tamaño. Esqueleto torácico sin lesiones traumáticas ni infiltrativas evidentes. Nódulo hipodenso en el lóbulo tiroideo izquierdo. Reservorio de quimioterapia infraclavicular izquierdo, con extremo distal insinuado en vena cava superior.

Impresión:
Signos tomográficos de repermeabilización parcial de la trombosis yugular derecha descrita en estudio previo. Signos de trombosis venosa crónica braquiocefálica izquierda.